TC DE TÓRAX

HALLAZGOS:
Vía aérea principal permeable. No se observan focos de condensación ni nódulos sospechosos. Pequeño nódulo de 2 mm calcificado ápico posterior izquierdo (imagen 81), benigno. Superficies pleurales sin alteraciones. Corazón de tamaño normal. Pericardio fino. Grandes vasos mediastínicos de trayecto y calibre conservado. No se observa adenopatías mediastínicas. Destaca pequeña adenopatía axilar derecha, ovalada y con pérdida casi completa del hilio graso de 14 mm, otras redondeadas bilaterales subcentimétricas. No se identifican lesiones óseas de aspecto agresivo. Pequeño foco esclerótico en el quinto arco costal izquierdo, no agresivo.

IMPRESIÓN DIAGNÓSTICA:
Sin hallazgos pulmonares de significado patológico. Pequeña adenopatía axilar derecha.